Informe de TC de tórax

Hallazgos:
Árbol traqueo-bronquial principal permeable. Patrón de atenuación inhomogéneo asociado a engrosamiento bronquial difuso bilateral, ya presente en estudios previos, lo que puede traducir enfermedad de la vía aérea. Enfisema centrolobullillar no confluente, de predominio en lóbulos superiores. No se observa focos de condensación ni nódulos sospechosos. No se aprecia derrame pleural ni pericárdico. Corazón de tamaño normal. Grandes vasos mediastínicos de trayecto y calibre conservado. Ateromatosis mixta aórtica, coronaria y en troncos supraaórticos. Prótesis valvular endovascular en el plano aórtico. No se observan adenopatías mediastínicas. Esqueleto torácico sin lesiones infiltrativas evidentes.

Impresión diagnóstica:
Leve enfisema pulmonar y signos de enfermedad de vía aérea. Ateromatosis aortocoronaria y de troncos supraaórticos.